TC de tórax
Hallazgos: Árbol traqueo-bronquial principal permeable. Pulmones sin imágenes de condensación, no han aparecido nódulos sospechosos. Leve enfisema centrolobulillar similar. Superficies pleurales y pericardio sin alteraciones. Corazón de tamaño normal. Grandes vasos mediastínicos de calibre y trayecto normales. Aorta con calcificaciones en sus paredes. Adenopatía hiliar izquierda de igual tamaño que en el estudio previo, mide 19 mm en el eje mayor. Esqueleto torácico sin lesiones traumáticas ni infiltrativas. Reservorio de quimioterapia en pared torácica derecha, con extremo distal en vena cava superior.
Impresión diagnóstica: Examen sin hallazgos sugerentes de diseminación torácica. Leve enfisema. Adenopatía hiliar izquierda sin cambios. Ateromatosis cálcica aórtica.